Informe de TC de tórax
Descripción de hallazgos: Árbol traqueo-bronquial principal permeable. Escasas imágenes de enfisema. Pequeñas imágenes quísticas aisladas menores de 10 mm. Finas densidades lineales biapicales, de aspecto cicatricial. Tenues banda atelectasica basal derecha. No se observan nódulos pulmonares sospechosos. Superficies pleurales y pericardio sin alteraciones. Corazón de tamaño normal. Grandes vasos mediastínicos de trayecto y calibre normales, con placas de ateroma calcificado en arco aórtico y vasos supra aórticos. No se observan linfonodos mediastínicos aumentados de tamaño. Esqueleto torácico sin lesiones.
Impresión: Escasas imágenes de enfisema.